Tomografía computada de tórax

Hallazgos:
Artefacto de movimiento respiratorio que limita en parte la interpretación del examen. Hipoinsuflación global. Se ha retirado tubo endotraqueal. Abundante contenido endoluminal que ocupa el bronquio fuente izquierdo con extensión al árbol bronquial del LII, con persistencia de la atelectasia total de ese lóbulo. Atelectasia parcial del LID y de la língula, sin cambios. Significativa disminución de las opacidades en vidrio esmerilado, persistiendo en las regiones posteriores de ambos campos pulmonares. Ha disminuido significativamente el derrame pleural izquierdo, actualmente leve a moderado, con persistencia de los signos de loculación. Leve derrame pleural derecho, de menor cuantía. Corazón de tamaño normal. No se observa derrame pericárdico. Tronco de la arteria pulmonar de 31 mm de diámetro. Restantes grandes vasos mediastínicos de trayecto y calibre normal. Catéter venoso de inserción periférica derecho con extremo distal en vena braquicefálica derecha. Significativa disminución del tamaño de las adenopatías retropectorales izquierdas. No se observa adenopatías mediastínicas. Nódulo tiroideo izquierdo parcialmente exofítico de 8 mm sin cambios. Persiste edema de las partes blandas de la pared toráco-abdominal. No se observa lesiones óseas de aspecto agresivo.

Impresión:
Significativa disminución del derrame pleural izquierdo, actualmente leve a moderado, con persistencia de los signos de loculación. Leve derrame pleural derecho, de menor cuantía. Abundante contenido endoluminal que ocluye el bronquio fuente izquierdo y bronquios del LID con subsecuente atelectasia total de este lóbulo. Atelectasia parcial del LID y língula sin cambios. Significativa regresión del compromiso parenquimatoso pulmonar. Resolución de las adenopatías retropectorales izquierdas. Resto sin cambios significativos.